Hallazgos: Tráquea y bronquios principales permeables. Engrosamiento bronquial difuso e imágenes de impactación mucosa, predominantemente en ambas bases pulmonares. Opacidades nodulares y pequeños focos de relleno alveolar peribronquiales en segmentos basales posteriores de ambas bases pulmonares. No se observan nódulos pulmonares sospechosos. Nódulo calcificado en segmento posterior del lóbulo superior derecho, benigno. No se identifica derrame pericárdico y pleural. Corazón de tamaño normal. Extensas calcificaciones en vasos coronarios y en el plano valvular aórtico. Distancia mínima borde posterior esternón- pared del VD de 20 mm. Grandes vasos mediastínicos de calibre y trayecto conservados. Algunas placas ateromatosas calcificadas aórticas en todos sus segmentos, con mayor compromiso del arco aórtico. Placas ateromatosas calcificadas en ambas arterias subclavias (mayor a izquierda), y algo más escasas en origen de carótida común izquierda y en el tronco braquiocefálico derecho. No se observan linfonodos mediastínicos mayores de 10 mm. Esqueleto torácico sin lesiones traumáticas ni infiltrativas evidentes. En segmentos visibles del colon se identifica una lesión cortical renal izquierda con densidad líquida (2 UH) de 18 mm, que posiblemente corresponda a un quiste. Divertículos colónicos, sin signos de complicación.
Impresión: Imágenes de impactación mucosa y signos de bronquiolitis infecciosa bibasal con algunas opacidades de relleno alveolar peribronquiales. Ateromatosis aorto coronaria y de vasos supraaórticos. Calcificaciones en anillo valvular aórtico. Diverticulosis colónica. Quiste renal izquierdo.